DESCRIPCIÓN DE HALLAZGOS:
Leve artefacto de movimiento respiratorio. Vía aérea principal permeable. No se observan focos de condensación ni nódulos pulmonares mayores de 3 mm. Leve derrame pleural bilateral. Grandes vasos mediastínicos de calibre conservado. Corazón aumentado de tamaño. Moderado derrame pericárdico. Linfonodos mediastínicos paratraqueales superiores e inferiores bilaterales, paraaórticos e hiliares izquierdos aumentados de tamaño hasta 9 mm. Calcificaciones en arterias coronarias.

IMPRESIÓN:
Derrame pericárdico moderado. Cardiomegalia. Ateromatosis de arterias coronarias. Leve derrame pleural bilateral. Linfonodos mediastínicos levemente aumentados de tamaño.